HALLAZGOS: Árbol traqueo-bronquial principal permeable, con leve engrosamiento de las paredes bronquiales y algunos fenómenos de impactación mucosa periféricos. Pulmones sin imágenes de condensación. Múltiples pequeños nódulos pulmonares bilaterales menores de 4 mm. No se observa nódulos sospechosos. Leve enfisema paraseptal y centrolobulillar de predominio en lóbulos superiores. Leve engrosamiento pleuropulmonar apical y posterior bilateral de aspecto cicatricial, que a izquierda se asocia a algunas bulas subpleurales apicales de hasta 28 mm. Atelectasias subsegmentarias lingular y basal posterior derecha. Superficie pericárdica sin alteraciones. Corazón de tamaño normal. Grandes vasos mediastínicos de trayecto y calibre normales. No se observa linfonodos mediastínicos aumentados de tamaño. Esqueleto torácico sin lesiones infiltrativas evidentes. Acuñamiento anterior de cuerpos vertebrales dorsales medios Tiroides de tamaño normal, con algunos nódulos hipodensos de hasta 8 mm. Pequeña hernia hiatal por deslizamiento. Algunas imágenes quísticas renales corticales y parapiélicas bilaterales. Leve dilatación de la vía biliar extrahepática de hasta 8 mm, sin un factor obstructivo identificable.
IMPRESIÓN DIAGNÓSTICA: Leve enfisema pulmonar, con bulas apicales izquierdas. Pequeños nódulos pulmonares bilaterales, indeterminados. Nódulos tiroideos.